INFORME DE TC DE TÓRAX

HALLAZGOS:
Tráquea y bronquios principales permeables, de calibre normal. Escasas secreciones en bronquio fuente izquierdo. Pulmones adecuadamente insuflados. Los nódulos pulmonares conocidos han disminuido significativamente en cantidad y tamaño con menor halo en vidrio esmerilado, algunos de ellos se encuentran cavitados y con contenido aéreo. No ha aparecido derrame pleural, neumotórax ni atelectasias. No se observa linfonodos mediastínicos mayores de 10 mm. Corazón de tamaño normal. Sin derrame pericárdico. Grandes vasos mediastínicos de trayecto y calibre normal. Ateromatosis aórtica calcificada. Se ha retirado el catéter venoso central derecho. Esqueleto torácico sin lesiones infiltrativas ni traumáticas evidentes. Espondilosis dorsal.

IMPRESIÓN DIAGNÓSTICA:
Embolías sépticas en resolución, con disminución en número y tamaño de los nódulos pulmonares. Ateromatosis aórtica.